TC de tórax

Hallazgos:
Tráquea y bronquios principales permeables. Adenopatías hiliares y mediastínicas bilaterales y simétricass, sin cambios con respecto a tomografía computada realizada el 06.06.2017. Grandes vasos mediastínicos de trayecto y calibre normales. Persiste el foco de atenuación en vidrio esmerilado, con componente micronodular y engrosamiento septal interlobulillar nodular en el lóbulo inferior derecho. Banda atelectásica cicatricial en el lóbulo superior derecho. Nódulo sólido poligonal de 6 mm en el segmento anterior del LSD (imagen 124, serie 1), con aspecto de linfonodo intrapulmonar. Corazón de tamaño normal. . Leve derrame pericárdico. No se observa derrame pleural. Esqueleto torácico sin lesiones destructivas ni infiltrativas evidentes.

Impresión:
Adenopatías hiliares y mediastínicas bilaterales simétricas asociadas a engrosamiento nodular de septos interlobulillares y foco de atenuación en vidrio esmerilado. Como primera posibilidad se plantea Sarcoidosis y menos probable un cuadro linfoproliferativo. Derrame pericárdico.